Tomografía computada de tórax

Hallazgos:
Examen técnicamente adecuado, con buena opacificación de la arteria pulmonar y sus ramas. Pequeño defecto de llene central en la rama arterial para el segmento basal posterior del lóbulo inferior derecho, compatible con trombo. Tronco de la arteria pulmonar persiste dilatado, mide 34 mm de diámetro, sin variaciones significativas. Arterias bronquiales de calibre conservado. El resto de los grandes vasos mediastínicos sin alteraciones. Ateromatosis calcificada en el arco aórtico. Cámaras cardiacas de tamaño conservado, con relación VD/VI < 1. Estabilidad de la adenopatía paratraqueal inferior derecha, de 10 mm. Superficies pleurales y pericardio sin alteraciones. Árbol traqueo-bronquial principal permeable. Se ha hecho evidente un foco de condensacióndel segmento posterior del lóbulo superior derecho. Se mantienen sin variaciones significativas el compromiso pulmonar difuso caracterizado por presencia de opacidades reticulares y persistencia de vidrio esmerilado bilateral y áreas de mosaico. Bronquiectasias por tracción similares a estudio previo. No se reconoce panalización. Esqueleto torácico sin lesiones infiltrativas ni destructivas. Leve espondilosis dorsal. Resto estudio sin variaciones significativas.

Impresión:
Hallazgos compatibles con tromboembolismo pulmonar segmentario lobar inferior derecho, sin signos de sobrecarga ventricular. Dilatación de arteria pulmonar, sin cambios significativos. Estabilidad de la enfermedad pulmonar difusa. Resto sin cambios.